Antecedentes: Ca gástrico en control. Se dispone de tomografía computada del 17 de junio del 2019.
Hallazgos: Tráquea y bronquios permeables. Persiste un nódulo de 3 mm en lóbulo superior derecho (imagen 153) sin variaciones. No se han agregado nuevas lesiones nodulares pulmonares. No se observa derrame pleural. Corazón de tamaño normal. Ateromatosis coronaria. Arteria pulmonar de calibre normal. Aorta de calibre normal. Catéter de quimioterapia subclavio izquierdo con extremo distal en la unión cavo atrial. No se han agregado adenopatías mediastínicas. No se observan lesiones óseas.
Impresión diagnóstica: Pequeño nódulo pulmonar en el lóbulo superior derecho, estable.